TC de tórax

Descripción de hallazgos:
Vía aérea principal permeable. Tubo traqueal con extremo distal a 25 mm de la carina. Leve mejor insuflación pulmonar, persistiendo atelectasia parcial de ambos lóbulos inferiores. Focos de relleno alveolar y vidrio esmerilado bilaterales peribroncovasculares en prácticamente todos los lóbulos, los cuales respecto a estudio previo han aumentado, siendo más evidente este mayor compromiso en lóbulo superior izquierdo, língula y lóbulo medio. Leve derrame pleural bilateral de menor cuantía y de densidad líquida. Grandes vasos mediastínicos de trayecto y calibre habitual. Corazón de tamaño normal. No ha aparecido derrame pericárdico. Catéteres venosos yugulares derechos con extremos distales en vena cava superior y aurícula derecha. Catéter venoso epicutáneo izquierdo con extremo distal en aurícula derecha. Sonda enteral avanzada infradiafragmática. Rasgos de fracturas costales anteriores sin mayores cambios. ANTECEDENTES CLÍNICOS Neumonía multifocal en control, con progresión de los focos de relleno alveolar bilateral. Derrame pleural bilateral de menor cuantía, actualmente leve. El resto del estudio no presenta cambios significativos.